TOMOGRAFÍA COMPUTADA DE TÓRAX

HALLAZGOS:
Árbol traqueo-bronquial principal permeable. No se observa focos de condensación. Los nódulos pulmonares calcificados en pulmón derecho persisten sin cambios significativos respecto a estudio previo (imágenes 31 y 62). No han aparecido nuevos nódulos. Atelectasias subsegmentarias del lóbulo medio de la língula persisten sin cambios. El engrosamiento pleural bibasal con imágenes hiperdensas en su interior, secundario a pleurodesis, no presenta cambios. Corazón de tamaño normal. No se observa derrame pericárdico. Grandes vasos mediastínicos de calibre normal. Ateromatosis aórtica coronaria y de troncos supraaórticos sin cambios. No se observa linfonodos mediastínicos ni hiliares aumentados de tamaño, sin embargo se observan adenopatías axilares izquierdas de hasta 14 mm. que han aumentado de tamaño respecto a estudio previo. La adenopatía yuxtafrénica derecha persiste sin cambios significativos. El esqueleto torácica no presenta lesiones óseas traumáticas ni destructivas. Reservorio de quimioterapia pectoral izquierdo con catéter con su extremo distal en vena braquiocefálica izquierda.

IMPRESIÓN DIAGNÓSTICA:
Adenopatías axilares izquierdas. Resto del examen sin cambios significativos respecto a estudio previo.